Hallazgos: A nivel del esófago cervical ya no se observa la colección hidroaérea descrita en estudio previo, y en este sector se ha instalado un drenaje percutáneo que se exterioriza por la región cervical anterior. Tampoco observo otras colecciones. Extenso defecto post quirúrgico de las partes blandas superficiales de la región cervical anterior infrahioidea. Sonda enteral por esófago torácico con extremo distal a nivel abdominal. Edema generalizado del tejido celular subcutáneo y tejido adiposo mediastínico. La porción visible de los vasos cervicales, subclavios, supraaórticos y vasos mediastínicos de aspecto normal. Cardiomegalia global con signos con infarto antiguo. Valvulopatía aórtica. Calcificación de la válvula aórtica y de las arterias coronarias. Pericardio fino. Derrame pleural bilateral, de mayor cuantía que en estudio previo, condensación atelectásica de los lóbulos inferiores.